Tomografía computada de tórax

Hallazgos:
Árbol traqueo bronquial principal permeable. Moderado derrame pleural izquierdo asociado a atelectasia del lóbulo inferior. Pequeña banda atelectásica basal lateral derecha. No se identifican focos de consolidación pulmonar parenquimatosa. Leve derrame pericárdico. Corazón de tamaño normal. Ateromatosis cálcica de arterias coronarias. Grandes vasos mediastínicos de trayecto conservados. Arteria pulmonar mide 22 mm. Se observa catéter venoso subclavio derecho con extremo distal en vena cava superior, no identificando imagen de trombo en su trayecto. Linfonodos de la región supra aórtica aumentados de tamaño, el mayor paratraqueal superior izquierdo mide 11 mm. Esqueleto torácico sin lesiones traumáticas ni infiltrativas. Discopatía multisegmentaria con espondilosis dorsal.

Impresión:
Moderado derrame pleural izquierdo asociado a atelectasia pasiva del lóbulo inferior. Leve derrame pericárdico. Linfonodos mediastínicos aumentados de tamaño.